Hallazgos:
Arbol tráqueo-bronquial principal permeable. Moderado enfisema centrolobulillar y paraseptal , predominantemente en lóbulos superiores. Bulas apicales subpleurales bilaterales, la mayor de 32 mm en el lóbulo superior derecho. Opacidades reticulares, de predominio periférico en lóbulos inferiores asociada a bronquiectasias por tracción y pequeños focos de panalización. Los cambios enfisematosos y las opacidades reticulares, así como las bronquiectasias descritas no presentan cambios significativos con respecto al estudio previo del 29-05-2014. Nódulo sólido subpleural de 4 mm apical derecho (imagen 23), nódulo subpleural de 5 mm en LID (imagen 88) y otro ovalado de 5 mm X 14 mm subpleural en LSI (imagen 54), no evidentes en estudio previo. El seno costofrénico derecho de nódulo cavitado subpleural de 11 mm. (Imagen 149) En retrospectiva correspondiente a un nódulo sólido en estudio previo. Corazón de tamaño normal. Grandes vasos mediastínicos de trayecto y calibre normal. No se observa derrame pleural. Linfonodos mediastínicos menores de 10 mm a excepción de uno subcarinal que mide 12 mm. No se observan lesiones óseas torácicas traumáticas ni destructivas.

Impresión:
Enfisema pulmonar asociado a fibrosis, sin cambios. Varios nódulos pulmonares subpleurales, uno de ellos cavitado.